TC de tórax

Descripción de hallazgos:
Árbol tráqueo bronquial principal permeable. Pulmones sin imágenes de condensación. Persiste el pequeño nódulo subsólido de 5 mm en el segmento apical del lóbulo superior derecho, sin cambios. Leve enfisema paraseptal sin cambios. Placas pleurales parcialmente calcificadas diafragmáticas bilaterales y en la región anterior del hemitórax izquierdo sin cambios. Corazón de tamaño normal. Pericardio sin alteraciones. Trombo central en la vena yugular izquierda. Restantes vasos mediastínicos de calibre y trayecto habituales. Ateromatosis calcificada aórtica y coronaria. No se observa linfonodos mediastínicos aumentados de tamaño. Esqueleto torácico sin lesiones traumáticas ni infiltrativas.

Impresión diagnóstica:
Trombosis venosa profunda yugular izquierda de aspecto agudo. Pequeño nódulo subsólido pulmonar derecho, sin cambios. Placas pleurales calcificadas bilaterales compatibles con enfermedad pleural relacionada a asbesto. Leve enfisema pulmonar. Ateromatosis aortica y coronaria.